HALLAZGOS:
Examen limitado por artefacto movimiento, Tráquea y bronquios principales permeables. Leve engrosamiento bronquial difuso. Enfisema pulmonar centrolobulillar y paraseptal moderado, mayor en las regiones superiores. No se identifican focos de condensación ni nódulos sospechosos. Han aparecido algunas áreas parcheadas de vidrio esmerilado en el lóbulo superior y medio derechos, que podrían tener un origen inflamatorio-infeccioso. Ha aparecido leve derrame pleural bilateral, con componente intracisural a derecha. Corazón de tamaño normal. Pericardio sin alteraciones. Ateromatosis coronaria. El tronco arteria pulmonar mide 30 mm. Resto de grandes vasos mediastínicos de trayecto y calibre normal. Ateromatosis de la aorta torácica y vasos supraaórticos. Catéter de hemodiálisis izquierdo con extremo distal en vena ácigos, hasta 32 mm. Vía venosa central derecha con extremo distal en vena cava superior. Múltiples linfonodos mediastínicos, todos menores de 10 mm. Pequeña hernia hiatal. Esqueleto torácico sin lesiones óseas de aspecto agresivo. Pared torácica: Líquido en la región dorsal derecha sin captación de medio de contraste.

IMPRESIÓN:
Catéter de hemodiálisis en la vena ácigos. Leve derrame pleural bilateral. Enfisema pulmonar sin cambios.